Tomografía computada de tórax

Antecedentes:
Obs mediastinitis. Anastomosis esófago-gástrica cervical hace de 8 días.

Hallazgos:
Se observa una sonda nasoyeyunal que se extiende desde la región del esófago cervical hasta el duodeno. Estómago ascendido a través del mediastino anterior, con anastomosis esófago - gástrico proximal a nivel de la región esternoclavicular izquierda. Rodeando la anastomosis y bajo el plano cutáneo de la región cervical izquierda y extendiéndose hasta el plano profundo del mediastino superior prevascular se observa moderado aumento de densidad mal definido, con aspecto de cambios inflamatorios asociado a imágenes aéreas que siguen un recorrido a modo de un trayecto fistuloso hasta la piel de la región supraesternal. Se identifican dos colecciones bien definidas, una de 11,4 x 23,6 mm en la base de la región cervical izquierda que impresiona drenar basal hacia la piel, y otra de 21 x 12,4 mm en el mediastino superior bajo la región esternoclavicular derecha. Hacia inferior los cambios inflamatorios no sobrepasan la región del manubrio esternal en el mediastino. No se observan signos de osteólisis. Articulaciones externo claviculares de morfología conservada. Glándula tiroides estructura de morfología conservada. Retornos venosos sistémicos normales. Leve disminución de calibre de la vena braquiocefálica derecha. Troncos supraaórticos permeables de calibre conservado. Corazón de tamaño normal. Tráquea y bronquios permeables. Secreciones en la tráquea. Bandas atelectásicas basales posteriores bilaterales. Derrame pleural marginal izquierdo.

Impresión diagnóstica:
Hallazgos compatibles con dehiscencia de la anastomosis esofagogástrica, con cambios inflamatorios cervicales inferiores, del mediastino superior y un trayecto fistuloso hacia la superficie cutánea. Pequeña colección en el mediastino y colección cervical inferior izquierda.